HALLAZGOS:
Árbol tráqueo-bronquial principal permeable. Lobectomía superior izquierda. Grandes vasos mediastínicos de trayecto y calibre normal. El tronco de la arteria pulmonar mide 33 mm. Disminución de volumen del pulmón izquierdo, con desplazamiento del mediastino hacia lado ipsilateral, Bandas cicatriciales en ambos ápices pulmonares, asociado a bronquiectasias quísticas y varicosas, mayores a izquierda. También se observan bandas cicatriciales en el lóbulo inferior izquierdo, asociado a bronquiectasias por tracción. Condensación con broncograma aéreo del lóbulo inferior izquierdo. Derrame pleural laminar derecho. Linfonodos mediastínicos menores de 10 mm. Corazón de tamaño normal.

IMPRESIÓN DIAGNÓSTICA:
Condensación del lóbulo inferior izquierdo, de aspecto neumónico. Cambios cicatriciales y bronquiectasias en ambos pulmones. Lobectomía superior izquierda. Dilatación de la arteria pulmonar.